Informe de TC de tórax

Hallazgos:
Vía aérea principal permeable. Leve enfisema pulmonar. Mínima fibrosis cortical anterior en campo pulmonar izquierdo. No se observan condensaciones ni nódulos en el parénquima pulmonar. No se identifica derrame ni engrosamientos pleurales. . Grandes vasos mediastínicos de calibre normal. No se observan linfonodos mediastínicos aumentados de tamaño. Esófago de calibre normal. Esqueleto torácico sin lesiones traumáticas ni infiltrativas evidentes.

Impresión:
Examen sin evidencias de diseminación torácica. Cardiomegalia.